Informe de TC de tórax

Hallazgos:
Árbol traqueo bronquial principal permeable. Grandes vasos mediastínicos de calibre y trayecto conservados. Persisten focos de condensación ubicados en segmentos apicoposterior del LSI, segmento superior y segmento basal posterior del lóbulo inferior izquierdo, sin elementos sugerentes de cavitación. El patrón micronodular que compromete ambos pulmones ha disminuido en relación a control previo. No se observan signos de neumotórax ni derrame pleural. Adenopatías mediastínicos e hiliares izquierdas, paraaórticas izquierdas, ventana aortopulmonar, pretraqueales y subcarinales, de ellos hasta 13 mm de diámetro menor, sin áreas sugerentes de necrosis. Han disminuido de tamaño con respecto a examen previo, Corazón de tamaño normal. Leve derrame pericáridico.

Impresión:
Control de TBC, con disminución de tamaño de los focos de condensación, patron micronodular y adenopatías mediastínicas.